TC de tórax
Hallazgos: Examen técnicamente adecuado, con buena opacificación de la arteria pulmonar y sus ramas. No se observan defectos de llene en el árbol arterial pulmonar compatibles con trombos. Cámaras cardiacas de tamaño conservado, con relación VD/VI < 1. Sin derrame pericárdico. Tronco de la arteria pulmonar de 23 mm de diámetro. Resto de los grandes vasos mediastínicos de calibre normal. Ateromatosis parcialmente calcificada de la aorta, vasos supraaórticos y arterias coronarias. No se observan linfonodos mediastínicos aumentados de tamaño. Árbol traqueo-bronquial principal permeable. Extenso foco de condensación-atelectasia que compromete prácticamente la totalidad del lóbulo inferior derecho y una pequeña parte del lóbulo medio y del segmento posterior del lóbulo superior derecho. Escasas condensaciones en segmento basal posterior izquierdo. Sin derrame pleural ni neumotórax. Esqueleto torácico sin lesiones óseas de aspecto agresivo. Fractura antigua consolidada del noveno arco costal posterior izquierdo.
Impresión diagnóstica: Examen sin evidencias de tromboembolismo pulmonar. Neumonía multifocal, predominantemente lobar inferior derecha con patrón atípico para COVID-19.